Hallazgos:
Vía aérea principal permeable. No se observa imagen de condensación. Extenso enfisema paraseptal y centrolobulillar difuso, con compromiso predominante en lóbulos superiores. Ambas cisuras mayores y la cisura menor son incompletas. Densidades irregulares, calcificadas, de aspecto residual en ambos vértices pulmonares. No se observa derrame pleural ni neumotórax. Grandes vasos mediastínicos de trayecto y calibre conservados, con placas de ateromas calcificadas parietales aórticas y en troncos supraaórticos. Corazón de tamaño normal. Linfonodos hiliares y mediastínicos calcificados. No se observa linfonodos mayores de 10 mm.

Impresión:
Enfisema pulmonar. Ateromatosis cálcica aórtica y de troncos supraaórticos.